Informe de TC de tórax

Descripción de hallazgos:
Árbol traqueo-bronquial principal permeable. Severo enfisema paraseptal y centrilobulillar de predominio en lóbulos superiores. Opacidades centrilobulillares, algunas de ellas con patrón de árbol en brote, de predominio en las bases pulmonares, mayor a derecha. No se observan imágenes de condensación No se observa derrame pleural. Corazón de tamaño normal. Grandes vasos mediastínicos sin alteraciones. Linfonodos mediastínicos de tamaño conservado. Esqueleto torácico sin alteraciones significativas.

Impresión:
Severo enfisema paraseptal y centrilobulillar de predominio en lóbulos superiores. Opacidades centrilobulillares, algunas de ellas con patrón de árbol en brote, de predominio en las bases pulmonares, que pueden corresponder a un cuadro infeccioso.